Hallazgos:
Tráquea y árbol bronquial principal permeable. Escasas secreciones en tráquea. No se observa focos de condensación. Opacidad pulmonar focal en vidrio esmerilado en el segmento superior del lóbulo inferior derecho de 22 mm en su eje mayor, medido en el plano coronal (imagen 117). Opacidades nodulares en vidrio esmerilado en el segmento anterior del lóbulo superior derecho (84), segmento basal posterior del lóbulo inferior derecho (153 y 191) y otras en el lóbulo inferior izquierdo (160 y 206) de hasta 9 mm. En el segmento basal posterior del lóbulo inferior derecho se observa un nódulo sólido de 4 mm (imagen 158). Atelectasia lineal en el lóbulo medio. Trazas de enfisema centrolobulillar. No se observa derrame pleural. Corazón de tamaño normal, calcificaciones coronarias y del anillo mitral. Pericardio sin alteraciones. Grandes vasos mediastínicos de calibre y trayecto normal. El tronco de la arteria pulmonar mide 28 mm. Ateromatosis calcificada de la raíz y arco aórtico, vasos supra-aórticos y aorta descendente Hernia hiatal. Espondilosis y osteocondrosis de la columna dorsal y lumbar. Lesiones focales hepáticas hipodensas y en el riñón derecho, de aspecto quístico. Engrosamiento nodular de la glándula suprarrenal izquierda.

Impresión:
Nódulos subsólidos pulmonares bilaterales, con una opacidad focal dominante en el lóbulo inferior derecho, de naturaleza indeterminada. Se sugiere controlar en tres a seis meses. Ateromatosis aórtica y coronaria. Hernia hiatal.